TC de tórax

Descripción de hallazgos:
Árbol traqueo-bronquial principal permeable. Opacidades en vidrio esmerilado en ambos lóbulos superiores y ambos lóbulos inferiores, mayor en el lóbulo superior izquierdo, de distribución peribroncovascular y algunas periféricas, que se asocian a focos de condensación en el aspecto posterior de los lóbulos superior izquierdo y ambos lóbulos inferiores. Densidades lineales peri lobulillares en patrón de empedrado. Ha aparecido derrame pleural bilateral de leve cuantía, mayor a izquierda que presenta densidades de hasta 50 UH. Dilatación de la arteria pulmonar, que mide de 36 mm de diámetro. Aorta y vena cava superior de calibre normal. Ateromatosis aórtica, de arterias coronarias y de troncos arteriales supraórticos. Corazón de tamaño normal. Escaso derrame pericárdico. Adenopatías paratraqueales anteriores de hasta 12 mm. Disminución de la altura del cuerpo vertebral de T10 y T9, con erosiones en las plataformas vetebrales y algunos fragmentos óseos pequeños en el espacio intervertebral T9-T10. Nódulo tiroideo derecho calcificado de 11 mm. Contenido hiperdenso en la vesícula biliar, posiblemente eliminación vicariante del medio de contraste.

Impresión:
Hallazgos imagenológicos inespecíficos para neumonía por COVID-19, por lo que se debe incluir éste y otros diagnósticos diferenciales. Dilatación de la arteria pulmonar, que puede estar en contexto de hipertensión pulmonar, Derrame pleural bilateral de reciente aparición y contenido denso, que puede tener origen hemático. Derrame pericárdico escaso. Fracturas del cuerpo vertebral de T9 y T10, asociado a erosiones de las plataformas vertebrales y fragmentos óseos pequeños. No es posible descartar proceso infeccioso subyacente.